Informe de TC de tórax
Hallazgos: Artefacto de movimiento que limita parcialmente la evaluación. Vía aérea central principal permeable. No observo focos de condensación ni nódulos sospechosos. Atelectasias bibasales con imagen de consolidación de aspecto atelectásico de los segmentos basales del lóbulo inferior izquierdo. Aumento del derrame pleural izquierdo, aún de leve cuantía, de densidad líquida y sin signos de loculación. Corazón de tamaño normal. Pericardio fino, sin derrame. Grandes vasos del mediastino de calibre y trayecto conservados. Linfonodos mediastínicos, hiliares y axilares menores de 10 mm. Esqueleto torácico sin cambios. Vía venosa yugular derecha con extremo distal en vena cava superior y extremo distal del catéter del reservorio de quimioterapia, insinuado en aurícula derecha. Cánula de instalación supraclavicular izquierda con extremo distal en espacio prevascular del mediastino anterior, con su extremo proximal radio denso discontinuo. Filtro en vena cava inferior. Sonda enteral con extremo distal en estómago.
Impresión: Leve aumento del derrame pleural izquierdo asociado a consolidación de aspecto atelectásico de los segmentos basales del lóbulo inferior. Cánula de instalación supra clavicular izquierda, con extremo distal en mediastino anterior. ¿vía venosa? ¿drenaje?.